Informe de TC de tórax
Descripción de hallazgos: Examen técnicamente adecuado, con buena opacificación de la arteria pulmonar y sus ramas. No se observa defectos de llene en el árbol arterial pulmonar compatibles con trombos. Dilatación del tronco de la arteria pulmonar, mide 33 mm. Relación arteria pulmonar / aorta menor de 1. Resto de grandes vasos mediastínicos de calibre normales. Placas parietales calcificadas en aorta y vasos supraaórticos. Corazón de tamaño aumentado, a expensas de dilatación de ambas aurículas, con relación VD/VI menor a 1. No se observa linfonodos mediastínicos aumentados de tamaño. Opacidades pulmonares en vidrio esmerilado bilaterales, algo mayores en ambas bases y focos de condensación de predominio central, más evidentes en LLSS asociados a moderado engrosamiento septal liso bilateral. Derrame pleural moderado a izquierda y leve a derecha, este último con componente intracisural. Árbol traqueo-bronquial principal permeable. Imágenes de condensación de aspecto atelectásico en algunos segmentos basales de ambos lóbulos inferiores, de predominio izquierdo. Esqueleto torácico sin lesiones destructivas evidentes.
Impresión diagnóstica: Examen sin evidencias de tromboembolismo pulmonar. Los hallazgos descritos plantean como primera posibilidad edema pulmonar en evolución, menos probable un compromiso inflamatorio-infeccioso. Cardiomegalia, con dilatación biauricular. Ateromatosis aórtica y de vasos supraaórticos.